Tomografía computada de tórax
Hallazgos: Árbol traqueo-bronquial principal permeable. Leve engrosamiento de las paredes de los bronquios principales. Pulmones regularmente insuflados, sin imágenes de condensación. Se observa dos nódulos de 4 mm, uno en la periferia del segmento lateral del lóbulo medio (imagen 90) y otro en el segmento apicoposterior del lóbulo superior izquierdo (imagen 39), ambos de naturaleza indeterminada. Nódulo de partes blandas, yuxtacisural y de forma triangular, en el segmento anterior del lóbulo inferior derecho, de 4 mm, con aspecto de linfonodo intrapulmonar. Pequeño nódulo calcificado, de 2 mm, en el segmento superior del lóbulo inferior derecho, benigno. Atelectasias subsegmentarias en ambos lóbulos inferiores, en lóbulo medio y en lóbulo superior derecho. Superficies pleurales y pericardio sin alteraciones. Corazón de tamaño normal. Ateromatosis coronaria. Aorta ascendente dilatada, mide 42 mm. El resto de los grandes vasos mediastínicos de trayecto y calibre normales. Placas de ateroma calcificadas marginales en el cayado aórtico. No se observan linfonodos mediastínicos aumentados de tamaño. Esqueleto torácico sin lesiones traumáticas ni infiltrativas evidentes. Hemangioma en el cuerpo vertebral T9, de 12 mm.
Impresión: Pequeños nódulos pulmonares, de naturaleza indeterminada. Dilatación de la aorta ascendente. Ateromatosis aorto- coronaria.